Tomografía computada de tórax
Hallazgos: Flap de disección desde la aorta descendente proximal hasta la bifurcación de la aorta abdominal. Aorta ascendente y arco de la aorta torácica sin flap de disección, hematoma intramural o ulcera penetrante ateroesclerótica. El tronco celiaco, arteria mesentérica superior, arterias renales, arteria mesentérica inferior y una arteria renal polar izquierda nacen del lumen verdadero. No se identifican signos de isquemia de órganos abdominales. Ramas supraaórticas de la aorta torácica, arterias iliacas comunes, iliacas internas e iliacas externas permeables y de calibre conservado. Eje porto-espleno-mesentérico y venas hepáticas permeables. Corazón de tamaño normal. Derrame pericárdico laminar. Linfonodos axilares y paratraqueales inferiores derechos aumentados de tamaño. Leve derrame pleural izquierdo Vesícula biliar distendida, de pared fina, con cálculos lipídicos en su interior. Riñones bien situados, con disminución de su tamaño y con adelgazamiento del parénquima. En el tercio superior del riñón derecho se identifica una masa sólida exofítica, que realza al contraste y que mide 32 mm. Quistes simples y parapiélicos bilaterales. En el flanco derecho se observa una neovejiga, con barro en su interior. En flanco izquierdo se observa colostomía y hernia paracolostomia con asas de ileon, sin evidencias de complicación. Hernia post incisional en la línea media con asas de intestino delgado, sin signos de complicación actual. Paniculitis mesentérica. No se observa líquido libre peritoneal. Linfonodos iliacos externos e inguinales aumentados de tamaño, miden hasta 34 mm.
Impresión: Disección aórtica tipo B de Stanford, desde la aorta descendente proximal a la bifurcación de la aorta abdominal, sin compromiso de sus ramas abdominales principales. Derrame pericárdico laminar. Leve derrame pleural izquierdo. Masa sólida renal derecha, de aspecto neoplásico. Adenopatias axilares, iliacas externas e inguinales bilaterales.